Antecedentes clínicos de Ca de piso de boca en control. Hallazgos. Tráquea con leve disminución del diámetro transverso. Tráquea y bronquios permeables. Leve engrosamiento difuso de las paredes bronquiales. Leve enfisema pulmonar centrolobulillar en ambos lóbulos superiores. Bandas lineales parenquimatosas probablemente cicatricial en segmento basal anterior del lóbulo inferior derecho, anterior del lóbulo superior ipsilateral y lóbulo medio. Discreto tapones mucosos la vía aérea distal. Nódulo de 4 mm del segmento basal anterior del lóbulo inferior derecho, con características de linfonodo típico (imagen 170 ). No hay evidencias de derrame pleural. Corazón de tamaño y configuración normales. Calcificaciones en arterias coronarias. Arteria pulmonar de calibre normal. Aorta de calibre normal, con múltiples placas de ateroma hipodensas algunas parcialmente calcificadas. Placas de superficie marcadamente irregular, con zonas ulceradas y polipoideas en aorta torácica descendente. Adecuada permeabilidad de troncos vasculares supraaórticos. No se identifican adenopatías en mediastino. Pequeñas varices periesofágicas. No se observan lesiones óseas destructivas. Cambio degenerativos de la columna dorsal. Como hallazgo incidental se observa daño hepático crónico con circulación colateral y esplenomegalia.
Impresión: Examen sin evidencias de diseminación al tórax por su enfermedad de base. Leve enfisema pulmonar. Leve engrosamiento difuso las paredes bronquiales asociado a una discreta signos de enfermedad la vía aérea pequeña. Ateromatosis aortocoronaria. Placa de alto riesgo en aorta torácica descendente. Daño hepático crónico asociado a pequeñas varices periesofágicas y esplenomegalia.